Hallazgos: Vía aérea principal permeable. No se observa focos de condensación ni nódulos de carácter sospechoso. Nódulo cisural derecho con aspecto de linfonodo intrapulmonar. No se observa derrame pleural. Grandes vasos mediastínicos de calibre normal. Calcificaciones parietales aórticas en el arco, no se observa calcificaciones en la aorta ascendente tubular. Corazón de tamaño normal, calcificaciones coronarias. No se observa derrame pericárdico. No se observaron adenopatías. Escaso tejido tímico en mediastino anterior, posiblemente hiperplasia. Disminución difusa de la densidad hepática. Sin lesiones óseas de carácter agresivo. Distancia mínima del pericardio a la tabla interna del esternón de 7 mm.
Impresión: Ateromatosis aortocoronaria. Esteatosis hepática difusa.